Hallazgos:
Árbol tráqueo-bronquial principal permeable. No se observan imágenes de condensación ni nódulos. Tenues imágenes reticulares intralobulillares subpleurales de predominio bibasal asociado a áreas con bronquilectasias por tracción, indicativo de fenómenos incipientes de fibrosis. No se observa panalización. No se observa derrame pleural. Grandes vasos mediastínicos de trayecto y calibre normal. Adenopatías subcarinales aumentadas de tamaño y con centro hipodenso, sugerente de necrosis. Caudal a ellas se observa imagen ovalada con calcificaciones en su interior en íntimo contacto e improntando el lumen esofágico, que puede corresponder a lesión submucosa v/s adenopatías calcificadas. Esófago distal presenta imagen sugerente de engrosamiento parietal. Linfonodos axilares bilaterales de hasta 10mm de diámetro menor. Corazón levemente aumentado de tamaño. Leve engrosamiento pericardico.

Impresión:
Cambios parenquimatosos pulmonares y pericardicos en contexto de enfermedad del tejido conectivo. Adenopatias subcarinales. Imagen sospechosa en esófago distal que se sugiere estudiar en forma dirigida.